Informe de TC de tórax
Descripción de hallazgos: Árbol traqueo-bronquial principal permeable. Engrosamiento difuso de las paredes bronquiales. Pulmones adecuadamente insuflados, sin imágenes de condensación ni nódulos sospechosos. Opacidades reticulares en la periferia de los lóbulos inferiores, con tenue vidrio esmerilado y algunas bronquiolectasias por tracción a derecha, que no se modifican significativamente en posición prono. Enfisema pulmonar paraseptal y centroacinar de predominio en lóbulos superiores. No se identifica derrame pleural. Corazón de tamaño normal. Pericardio sin alteraciones. Grandes vasos mediastínicos de trayecto y calibre normales. Ateromatosis aórtica. Arterias bronquiales dilatadas hasta 3 mm, nacen desde la aorta descendente proximal hacia ambos hilios pulmonares. No se observa linfonodos mediastínicos aumentados de tamaño. Algunos linfonodos hiliares hasta 9 mm. Esqueleto torácico sin lesiones. Cambios degenerativos de la columna dorsal. Hernia diafragmática posterior derecha con contenido adiposo.
Impresión: Sin evidencias de diseminación secundaria. Enfisema pulmonar moderado y algunos signos de enfermedad pulmonar difusa, que puede corresponder a neumonia descamativa. Ateromatosis aórtica. Leve dilatación de arterias bronquiales.